Antecedentes clínicos:
Obs enfermedad pulmonar intersticial asociada a Mesenquimopatía.

Hallazgos:
Tráquea y bronquios permeables. Secreciones en la tráquea. Engrosamiento bronquial bilateral. Cambios cicatriciales apicales bilaterales. Enfisema pulmonar centrolobulillar y paraseptal moderado con bulas de hasta 22 mm, mayor en la regiones medias y superiores. Leve aumento atenuación en vidrio esmerilado en la regiones medias e inferiores. Escaso reticulado subpleural. No se observan bronquiectasias, bronquiolectasias por tracción ni panalización. No se observan focos de condensación o nódulos sospechosos. Atelectasia cicatricial en el segmento medial del lóbulo medio y el subsegmento medial en el lóbulo inferior izquierdo. Placa pleural aislada con algunas calcificaciones en el hemitórax izquierdo. No se observa derrame pleural. Aorta torácica y arteria pulmonar de calibre conservado. Placas de calcio la pared aórtica y territorio coronaria izquierdo. Corazón de tamaño normal. No se observan adenopatías hiliares o mediastínicas. Estructura ósea sin lesiones destructivas o infiltrativas.

Impresión:
Enfisema pulmonar buloso. Leve aumento de atenuación en vidrio esmerilado periférico que puede estar en contexto de un compromiso intersticial relacionado al tabaco. El patrón es menos sospechoso de una NSIP. Aterosclerosis aórtica y coronaria.